Descripción de hallazgos:
No han aparecido nuevos focos de condensación. Se ha retirado el catéter venoso central de inserción periférica derecho. Tráquea y bronquios principales permeables. Bronquiectasia cilíndrica aislada del ápice pulmonar derecho, sin cambios. Enfisema centrolobulillar confluentes y paraseptal leve, estable. Los nódulos pulmonares bilaterales de distintos tamaños, sólidos, de distribución aleatoria, no presentan cambios. Derrame pleural bilateral, mayor a derecha, sin cambios. Atelectasias subsegmentarias en lóbulos inferiores. Leve derrame pericárdico. Lesiones del 9º y 11º arco costales posteriores izquierdos, fracturadas, sin cambios. Resto del estudio sin cambios significativos que consignar.